HALLAZGOS:
Examen técnicamente adecuado, con buena opacificación de la arteria pulmonar hasta sus ramas segmentarias. No se identifica defectos de llene en la circulación pulmonar que sugieran trombos. Tronco de la arteria pulmonar 27 mm de diámetro. Cámaras cardíacas de tamaño normal, con relación VD/VI < 1. Aorta de calibre normal, con algunas placas parietales calcificadas. No se observa adenopatías mediastínicas. Árbol traqueo-bronquial principal permeable. Divertículo traqueal posterolateral derecho. Atelectasias subsegmentarias en LSD y bibasales. Opacidades nodulares centrolobulillares en LM y língula, posiblemente inflamatorias. Superficies pleurales sin alteraciones. No se observa derrame pleural. Esqueleto torácico sin lesiones infiltrativas evidentes. Múltiples imágenes hipovasculares hepáticas, de aspecto quístico.

IMPRESIÓN:
Examen sin evidencia de tromboembolismo pulmonar. Opacidades nodulares centrolobulillares en LM y língula, posiblemente inflamatorias. Atelectasias subsegmentarias bilaterales.